TC de tórax

Hallazgos:
Árbol traqueo-bronquial principal permeable. Engrosamiento difuso de paredes bronquiales y focos de impactación mucosa bilaterales, asociadas a pequeños focos de de lleno alveolar periféricos, principalmente en lóbulo superior derecho y lóbulos inferiores, algunos hiperdensos en los lóbulos inferiores. Opacidades centrolobulillares con morfología en "árbol en brote" de distribución bilateral. Áreas de menor densidad del parénquima pulmonar, con menor número de estructuras vasculares, que sugiere bronquiolitis constrictiva. Superficies pleurales y pericardio sin alteraciones. Corazón de tamaño normal. Grandes vasos mediastínicos de trayecto y calibre normales. Ateromatosis calcificada aórtica. Adenopatías paratraqueal inferior izquierda de 11 mm, subcarinales de hasta 12 mm y parahiliar izquierda de 12 mm. Acuñamiento anterior de cuerpos vertebrales 5°, 6°, 8° y 10° compatibles con fracturas por aplastamiento. Secuelas de fracturas costales bilaterales. Calcificación en el seno renal derecho de 4 mm.

Impresión:
Focos de relleno alveolar y signos inflamatorios bronquiales bilaterales. Considerar entre las posibilidades diagnósticas ABPA. Adenopatías mediastínicas. Ateromatosis calcificada aórtica Fracturas por aplastamiento vertebrales multisegmentarias. Nefrolitiasis derecha no obstructiva.